Tomografía computada de tórax
Hallazgos: Vía aérea principal permeable, con secreciones en la tráquea y bronquio fuente derecho. Engrosamiento de las paredes bronquiales. Dilatación de bronquios segmentarios y subsegmentarios del lóbulo medio y lóbulos inferiores. No se observa focos de condensación. Opacidad nodular en vidrio esmerilado en el segmento anterior del lóbulo superior izquierdo de aproximadamente 14 mm (imagen 125). Pequeños nódulos calcificados pulmonares derechos, benignos. Imágenes aisladas de enfisema centrolobulillar. No se observa derrame pleural. Atelectasias en banda bibasales. Grandes vasos del mediastino de calibre conservado. Placas de ateroma calcificadas parietales aórticas y en troncos supraaórticos. Corazón de tamaño normal. Extensas calcificaciones en arterias coronarias. Stent coronario. No se observa derrame pericárdico. Linfonodos mediastínicos de tamaño normal. Esqueleto torácico sin lesiones destructivas. Pequeña hernia hiatal por deslizamiento. Sonda enteral avanzada a abdomen.
Impresión: Nódulo en vidrio esmerilado del lóbulo superior izquierdo. Se sugiere controlar en 3 meses. Bronquiectasias bibasales. Ateromatosis aortocoronaria. Hernia hiatal.